TC de tórax
Descripción de hallazgos: Vía aérea principal permeable. Traqueocele en el aspecto posterolateral derecho de la tráquea, no complicado. No se observa focos de condensación. Dos nódulos pulmonares sub-sólidos de 7 mm en segmento basal posterior del lóbulo inferior derecho y segmento basal lateral del inferior izquierdo (imágenes 224 y 200), sin cambios. Los nódulos sólidos subpleurales menores de 6 mm del lóbulo inferior izquierdo (imágenes 229 y 254), no presentan cambios. No se han agregado nuevos nódulos pulmonares. Banda atelectásica en lóbulo medio. Superficies pleurales y pericardio sin alteraciones. Corazón de tamaño normal. Grandes vasos mediastínicos de trayecto y de calibre normales. Reservorio quimioterapia en región pectoral derecha con extremo del catéter venoso en vena cava superior. No se observan linfonodos mediastínicos aumentado de tamaño. Esqueleto torácico sin lesiones destructivas. Lesión esclerótica en cuerpo vertebral de T4, con densidad mayor a 1200 UH, posiblemente un foco de enostosis, sin cambios. Prótesis mamarias bilaterales.
Impresión: Nódulos pulmonares conocidos, estables. Resto del estudio sin cambios.